INFORME DE TC DE TÓRAX

DESCRIPCIÓN DE HALLAZGOS:
Árbol traqueo bronquial principal permeable. Parénquima pulmonar sin imágenes de condensación. Patrón micronodular de distribución perilinfática y predominio en lóbulos superiores. Nódulos de mayor tamaño de 5 mm en lóbulo medio y de 8 mm de diámetro en lóbulo inferior derecho. Grandes vasos mediastínicos de calibre y trayecto conservado. Adenopatias paratraqueales inferiores y superiores derechos, paratraqueales inferiores izquierdos, subcarinales, hiliares derechos y izquierdos y subaorticos aumentados de tamaño hasta 19 mm. Corazón de tamaño normal. Superficies pleurales y pericárdica sin alteraciones. No se observa derrame pleural. Esqueleto torácico sin lesiones.

IMPRESIÓN:
Patron micronodular pulmonar asociado a adenopatias mediastinicas e hiliares, sugiere enfermedad granulomatosa tal como la sarcoidosis. Macronodulos en LM y LII que pueden estar en este mismo contexto, pero se sugiere controlar su evolucion con TC en 3 o 6 meses.